Tomografía computada de tórax

Descripción de hallazgos:
Árbol tráqueo bronquial principal permeable. No se observa focos de condensación ni nódulos de carácter sospechoso. Superficies pleurales y pericardio sin alteraciones. Corazón de tamaño normal. Grandes vasos mediastínicos de calibre y trayecto normales. El tronco de la arteria pulmonar mide 27 mm. No se observa linfonodos mediastínicos aumentados de tamaño. Esqueleto óseo sin lesiones destructivas evidentes. Nódulo tiroideo izquierdo, con extensión a mediastino superior, sin cambios respecto a estudio previo.

Impresión diagnóstica:
Estudio sin evidencias de diseminación secundaria. Nódulo tiroideo izquierdo.